TOMOGRAFÍA COMPUTADA DE TÓRAX
HALLAZGOS: Vía aérea principal permeable. Pulmones disminuidos de volumen. Enfermedad pulmonar intersticial fibrosante caracterizados por vidrio esmerilado bilateral parcheado peribroncovascular, de predominio en el lóbulo medio, língula y lóbulo inferior izquierdo, asociado a bronquiectasias por tracción sin cambios respecto a examen previo. No se identifica condensación ni aparición de nódulos sospechosos. Enfisema paraseptal leve. No se observa derrame pleural. Grandes vasos mediastínicos de calibre conservado. El tronco de la arteria pulmonar mide 25 mm. Corazón de tamaño normal, no se observa derrame pericárdico. Linfonodos mediastínicos en áreas de 10 mm. Esqueleto torácico sin lesiones traumáticas o destructivas. Clips mediastínicos y material de sutura en el lóbulo medio.
IMPRESIÓN: Enfermedad pulmonar difusa fibrosante no UIP, sin cambios respecto a estudio previo. Leve enfisema pulmonar.